Informe de TC de tórax

Descripción de hallazgos:
Vía aérea principal permeable. Ha disminuido de tamaño del foco de condensación del lóbulo superior derecho, actualmente limitado la periferia del segmento posterior, en este lóbulo se han agregado algunas opacidades en vidrio esmerilado peribroncovasculares en los restantes segmentos. También han aparecido pequeños focos de vidrio esmerilado peribroncovasculares en el lóbulo superior izquierdo. Atelectasia de los lóbulos inferiores, de similar tamaño. Se han resuelto las opacidades centrolobulillares en vidrio esmerilado de los lóbulos inferiores. Nódulo sólido en el segmento lateral del lóbulo medio, de 6 mm, sin cambios. No han aparecido otros nódulos. Leve derrame pleural derecho y moderado a izquierda. Grandes vasos mediastínicos con leve dilatación de la arteria pulmonar, mide 31 mm y extensas calcificaciones parietales aórticas. Drenaje anómalo de vena pulmonar superior izquierda a vena innominada. Corazón de tamaño normal. Calcificaciones coronarias. No se observa derrame pericárdico. Catéter central periférico izquierdo con extremo en vena cava superior. No se observaron adenopatías. Fracturas costales anteriores derechas, con signos de consolidación en evolución. Acuñamiento de cuerpo vertebral lumbar superior. Líquido peritoneal laminar en goteras parietocólicas.

Impresión:
Disminución de los focos de condensación bilaterales. Aparición de vidrio esmerilado en los lóbulos superiores, inespecífico, pudiera ser inflamatorio. Derrame pleural bilateral mayor a izquierda. El resto del examen sin cambios significativos.